TC de tórax

Hallazgos:
Árbol tráqueo bronquial principal permeable. No se observan imágenes de condensación ni nódulos mayores a 4 mm. Tenues opacidades en vidrio esmerilado en el aspecto periférico y posterior de ambos pulmones, los cuales persisten en prono y no presentan variaciones significativas respecto del examen previo. Algunas bandas atelectásicas subsegmentarias bibasales. Corazón de tamaño normal. No se observa derrame pericárdico. Grandes vasos mediastínicos son de trayecto y calibre normales. No se observan linfonodos mediastínicos aumentados de tamaño. Esqueleto torácico sin lesiones óseas destructivas.

Impresión:
Enfermedad pulmonar intersticial, posiblemente secundario a colagenopatía, sin variaciones significativas respecto a examen previo.